Hallazgos: Árbol traqueo-bronquial principal permeable. Pulmones bien insuflados, sin imágenes de condensación. Numerosos nódulos pulmonares, el mayor de 5 mm, sin cambios significativos respecto a examen previo. No se observa derrame pleural. Corazón de tamaño normal. Grandes vasos mediastínicos de trayecto y calibre normales. Linfonodos mediastínicos de tamaño conservado. Leve aumento de densidad del tejido adiposo del mediastino anterior, en el contexto de cambios postquirúrgicos. Esqueleto torácico sin alteraciones significativas.
Impresión: Sin hallazgos sugerentes de recidiva de su enfermedad de base. Nódulos pulmonares de aspecto benigno, estables durante más de dos años de seguimiento.